Informe de TC de tórax
Hallazgos: Tráquea y bronquios permeables y de calibre normal. En el parénquima se identifican varios nódulos de aspecto metastásico, uno de ellos en el segmento ápico posterior del lóbulo superior izquierdo de 11 mm, otro en el segmento superior del lóbulo inferior izquierdo de 13 mm, uno en el segmento superior del lóbulo inferior derecho de 15 mm, uno en el segmento lateral del lóbulo medio de 13 mm y por último un nódulo de 10 mm en el segmento lateral del lóbulo inferior izquierdo. Además se visualizan otros nódulos más pequeños, menores de 3 mm. Discreta condensación subpleural basal posterior bilateral. No se observa derrame pleural. Grandes vasos de configuración y calibre conservado. Corazón de tamaño normal. No se observan linfonodos hiliares o mediastínicos aumentados de tamaño. Nódulo en el istmo tiroídeo de 15 mm
Impresión diagnóstica: Nódulos pulmonares bilaterales compatibles con metástasis. Nódulo tiroideo.